Hallazgos: Se obtuvo una representación adecuada del territorio arterial pulmonar mediante una inyección de medio de contraste yodado endovenoso. El tronco de la arteria pulmonar se encuentra aumentado de calibre, alcanzando 3.5 cm. Las ramas intrapulmonares también se ven dilatadas, a proximal con afinamiento brusco hacia distal, no se observa defectos de llene, engrosamiento parietal ni ramas ocluídas. Las arterias bronquiales son de calibre normal. Aorta torácica de tamaño normal, no se encuentra comunicación entre la aorta y la arteria pulmonar. El ligamento arterioso se ve calcificado. Corazón aumentado de tamaño a expensas de cavidades derechas, con un ventrículo derecho que exhibe un diámetro de 6 cm., aplanamiento del septo interventricular, e hipertrofia alcanzando un espesor de la pared libre de 4 mm. Dilatación del anillo valvular tricuspideo hasta 4.5 cm., aumento de tamaño significativo de la aurícula derecha con incurvación a la izquierda del septo interauricular, donde no se demostró flujo de contraste. Abundante reflujo del medio de contraste hacia la vena cava inferior y las venas hepaticas. Opacidades en vidrio esmerilado peribroncovasculares en ambos lóbulos superiores, probablemente reflejando algún grado de edema intersticial, no se encontró atenuación en mosaico. No hay derrame pleural. Leve a moderado derrame pericárdico de distribución anterior, alcanzando un espesor de 13 mm. En los cortes que incluyen abdomen se advierte aumento de tamaño del hígado.
Impresión: Sin evidencias de tromboembolismo pulmonar agudo ni crónico. Signos de hipertensión pulmonar, sobre carga e hipertrofia del ventrículo derecho e insuficiencia tricuspídea. No se demuestra shunt aorto-pulmonar. Derrame pericárdico.